TC de tórax
Descripción de hallazgos: Árbol traqueo-bronquial principal permeable. Engrosamiento de paredes bronquiales con áreas de opacidad en vidrio esmerilado parcheadas, y leve engrosamiento de septos interlobulillares sugerente de edema. Moderado derrame pleural derecho, asociado a atelectasias pasivas de las de segmentos adyacentes. No se observa derrame pericárdico. Corazón de tamaño aumentado por crecimiento de la aurícula izquierda, con prótesis valvular mitral. Grandes vasos mediastínicos de calibre y trayecto conservados, con placas de ateromas calcificadas en la aorta, origen de los vasos supraaórticos y de las arterias coronarias. Adenopatía hiliar izquierda de 17 mm, sin cambios significativos con respecto al estudio previo. No han aparecido que linfonodos mediastínicos aumentado de tamaño. Esqueleto torácico sin lesiones traumáticas ni infiltrativas evidentes, con alambres de esternotomía.
Impresión: Moderado derrame pleural derecho. Engrosamiento de paredes bronquiales en ambos pulmones con áreas de opacidad en vidrio esmerilado parcheadas bilaterales sugerente de edema. Adenopatía hiliar izquierda, sin variaciones. Ateromatosis aorto-coronaria.